Descripción de hallazgos:
Examen limitado por artefacto de movimiento y adquisición en espiración. Aorta permeable, sin imágenes parietales hiperdensas ni flan de disección. Dilatación de la aorta ascendente y descendente de 42 y 36 mm respectivamente. Calcificaciones parietales aórticas y en troncos supraaórticos. Dilatación del tronco de la arteria pulmonar hasta 43 mm. No se observa defectos de llene en las ramas arteriales pulmonares principales sugerentes de trombos. Corazón globalmente aumentado de tamaño. Leve derrame pericárdico. Calcificaciones en arterias coronarias. Resto grandes vasos mediastínicos de trayecto y calibre normal. No se observan linfonodos mediastínicos aumentados de tamaño. Árbol tráqueo-bronquial principal permeable, con secreciones traqueales. Ascenso del hemidiafragma derecho. Pulmones con opacidades en vidrio esmerilado bilaterales de predominio central, mayores en los lóbulos superiores. Atelectasia parcial de lóbulo inferior izquierdo. Opacidades irregulares en la periferia del pulmón derecho, de aspecto atelectásico. Derrame pleural bilateral leve, mayor a izquierda, con densidad de líquido. Quiste en lóbulo medio de 8 mm. No se observan nódulos pulmonares sospechosos.

Impresión diagnóstica:
Opacidades en vidrio esmerilado bilaterales sugerentes de hemorragia alveolar. Signos de hipertensión pulmonar. Derrame pleural bilateral y derrame pericárdico leves. Cardiomegalia. Atelectasia parcial de lóbulo inferior izquierdo. Dilatación de aorta torácica. Ateromatosis cálcica aortocoronaria y de troncos supraaórticos.